Descripción de hallazgos: Árbol traqueo-bronquial principal permeable. Leve enfisema pulmonar paraseptal, sin cambios. Pequeña condensación del segmento superior del lóbulo inferior izquierdo, de similar extensión y características. Superficies pleurales y pericardio sin alteraciones. Corazón de tamaño normal. Pequeños defectos de llene hipodensos marginales (2) en la vena innominada, no oclusivos, sugerentes de pequeños trombos, en sitio donde previamente se localizaba catéter venoso epicutáneo. Grandes vasos mediastínicos de trayecto y calibre normales. No se observan linfonodos mediastínicos aumentados de tamaño. Esqueleto torácico sin lesiones de aspecto agresivo. Leve acuñamiento anterior de los cuerpos vertebrales de T6 y T7, sin cambios significativos. Fracturas del quinto y sexto arcos costales anteriores izquierdos, con signos de consolidación en evolución, sin cambios. En el plano dermo-epidérmico de la pared torácica anterior persisten las colecciones líquidas con realce periférico, que son de leve menor extensión.
Impresión: Pequeños trombos no oclusivos en la vena innominada. Colecciones líquidas dermo-epidérmicas de la pared torácica anterior, de leve menor extensión. Enfisema pulmonar, sin cambios. Resto del estudio sin nuevos hallazgos.